TC de tórax

Hallazgos:
Árbol traqueo-bronquial principal permeable. Quistes subpleurales biapicales y en segmentos superiores de ambos lóbulos inferiores de hasta 15 mm, que impresionan de aspecto enfisematoso. Menor densidad de los focos y opacidades nodulares en vidrio esmerilado de ambos lóbulos superiores y mínimas en lóbulo medio. No han aparecido nuevas lesiones parenquimatosas. Corazón de tamaño normal. No se observa neumotórax, derrame pleural ni pericárdico. Grandes vasos mediastínicos de trayecto y calibre normales. No se identifican adenopatías mediastínicas. Resto sin cambios.

Impresión diagnóstica:
Disminución de densidad de las opacidades en vidrio esmerilado bilaterales predominantes en ambos lóbulos superiores. No han aparecido nuevas lesiones parenquimatosas. Leve enfisema de predominio paraseptal y en regiones superiores.